Descripción de hallazgos:
Estructura y mineralización ósea conservada. Fractura de arco posterior de la 10° costilla derecha, cercano a la unión costovertebral. Fracturas no desplazadas de los arcos anteriores de la 4° a la 8° costillas a izquierda. Fractura levemente desplazada a nivel del tercio medio del esternón, asociada a un hematoma periesternal y aumento de la densidad de aspecto post contusional del tejido subcutáneo pre esternal. No se observa hematoma mediastínico. La aorta y la arteria pulmonar tienen calibre normal, si bien su valoración se ve limitada por no uso de contraste endovenoso. No se observa derrame pericárdico. Derrame pleural bilateral de leve cuantía. Pulmones poco insuflados, focos de condensación bibasales que impresionan de aspecto atelectásico. Arbol traqueobronquial principal permeable.

Impresión diagnóstica:
Fractura esternal. Fracturas costales múltiples bilaterales, no desplazadas. Mínimo derrame pleural bilateral.